Hallazgos:
Árbol traqueo-bronquial principal permeable. Pulmones adecuadamente insuflados, sin imágenes de condensación ni nódulos sospechosos. Enfisema paraseptal leve en lóbulos superiores. Tenues opacidades centrolobulillares en lóbulos superiores. Superficies pleurales y pericardio sin alteraciones. Corazón de tamaño normal. Calcificación de arterias coronarias y stent en la arteria circunfleja. Grandes vasos mediastínicos de trayecto normal. Calcificaciones parietales aórticas y de vasos supraaórticos. Tronco de la arteria pulmonar de 32 mm de diámetro. No se observan linfonodos mediastínicos ni axilares aumentados de tamaño. Esqueleto torácico sin lesiones infiltrativas ni traumáticas.

Impresión diagnóstica:
Examen negativo para neumonía. Enfisema pulmonar leve, signos de bronquiolitis respiratoria. Leve dilatación del tronco de la arteria pulmonar. Ateromatosis aortocoronaria y de vasos supraaórticos.